Tomografía computada de tórax
Hallazgos: Árbol traqueo bronquial principal permeable. No se observan imágenes de condensación. Nódulo sólido de 8 mm en el segmento basal lateral del lóbulo inferior izquierdo. Se identifican otros dos nódulos paracisurales de 7 mm en el segmento basal anteromedial del mismo lóbulo y uno de 6 mm en la língula. En el lóbulo medio, segmento medial se identifica pequeño nódulo de 2 mm y en relación a segmento basal anterior del lóbulo inferior derecho se identifica un nódulo sólido de 4 mm. Todos los nódulos antes descritos no presentan cambios respecto a examen previo. Corazón de tamaño conservado. Pleura y pericardio sin alteraciones. Grandes vasos mediastínicos de trayecto y calibre conservado. El tronco de la arteria pulmonar mide 22 mm, la aorta ascendente mide 31 mm. No se observan linfonodos mediastínicos aumentado de tamaño. No se observan lesiones óseas destructivas. Reservorio de quimioterapia de ubicación pectoral izquierda con su extremo distal a nivel de aurícula derecha. Pequeño nódulo hipodenso tiroideo izquierdo de 4 mm.
Impresión: Nódulos pulmonares bilaterales, sin cambios respecto a examen previo.